Informe de TC de tórax
Hallazgos: Árbol tráqueo-bronquial principal permeable. Grandes vasos mediastínicos de trayecto y calibre normal. Arco aortico con calcificaciones parietales Se observan opacidades en vidrio esmerilado subpleurales bilaterales tanto perifericas como peribroncovasculares, con respeto relativo de los senos costofrenicos, asociado a densidades lineales irregulares, reticulado intralobulillar con escasas bronquielectasias por tracción. No se observa derrame pleural Numerosos ganglios mediastinicos, algunos paratraqueales superiores derechos aumentados de tamaño hasta 11 mm. Corazón de tamaño normal.
Impresión diagnóstica: Enfermedad pulmonar difusa con discretos elementos de fibrosis, de patrón inconsistente con UIP